Hallazgos: Examen limitado por artefacto de movimiento mayor hacia las bases. Árbol traqueo-bronquial principal permeable. Pulmones parcialmente insuflados. No se observa foco de condensación. Nódulo sólido de 6 mm en el segmento superior del lóbulo inferior derecho (imagen 221) y otro de 7 mm subpleural en el segmento anterior del lóbulo superior izquierdo (imagen 156). Dos imágenes quísticas aisladas, la mayor de 11 mm en lóbulo superior izquierdo. Bandas atelectásicas subsegmentaria bibasales. Derrame pleural bilateral, de leve cuantía a derecha y laminar a izquierda. Corazón aumentado de tamaño a expensas de ambas aurículas. Mínimo derrame pericárdico. Grandes vasos mediastínicos de calibre normales. El tronco de la arteria pulmonar mide 27 mm. Pequeña burbuja de aire en la vena innominada. Adenopatías paratraqueales inferiores derechas, subcarinal y paraaórticas e hiliares, algunas de ellas calcificadas, de hasta 18 mm. En el esqueleto torácico no se observan lesiones óseas destructivas. Cambio degenerativos dorsales.
Impresión diagnóstica: Derrame pleural bilateral, de leve cuantía a derecha y laminar a izquierda. Cardiomegalia. Mínimo derrame pericárdico. Nódulos pulmonares izquierdos (2), de hasta 7 mm, se sugiere controlar entre 3-6 meses. Adenopatías mediastínicas, algunas de ellas calcificadas. Ateromatosis aórtica.